Informe de TC de tórax

Hallazgos:
Vía aérea principal permeable. No se observa condensaciones ni nódulos pulmonares sospechosos. Pequeños nódulos calcificados en el lóbulo medio, benignos. Grandes vasos mediastínicos permeables y de calibre normal. Reservorio de quimioterapia pectoral anterior derecho, con extremo de catéter en vena cava superior. Corazón de tamaño normal, no se observa derrame pericárdico. Linfonodos mediastínicos normales. No se observa derrame pleural. Esqueleto torácico sin lesiones traumáticas o destructivas.

Impresión:
Sin evidencias de diseminación secundaria.